Hallazgos:
Árbol traqueo-bronquial principal permeable. No se observa imágenes de condensación ni nódulos pulmonares sospechosos. Superficies pleurales y pericardio sin alteraciones. Corazón de tamaño normal. Ateromatosis calcificada aortica y de vasos coronarios. Pequeña calcificación en el tejido adiposo epipericardico izquierdo de 6 mm, inespecífica, sin cambios respecto a estudio previo. Grandes vasos mediastínicos de calibre y trayecto normales. Arteria pulmonar de 29 mm de diámetro. No se observa linfonodos mediastínicos mayores a 10 mm de diámetro menor. Esqueleto torácico sin lesiones traumáticas ni infiltrativas evidentes. Reservorio subcutáneo en región pectoral superior derecha con extremo distal de catéter en vena cava superior.

Impresión diagnóstica:
Examen sin evidencias de diseminación intratorácica de primario conocido. Ateromatosis aortocoronaria.